HALLAZGOS: El árbol bronquial presenta como variante anatómica un bronquio traqueal derecho desde el cual se origina el bronquio para el segmento anterior del lóbulo superior y el bronquio del segmento apical. Desde el bronquio intermedio emerge en forma aislada el bronquio para el segmento posterior del lóbulo superior derecho. Pequeño traqueocele en el aspecto póstero lateral de la traquea proximal. No se observa aumento de grosor de las paredes de la vía aérea. En los cortes en espiración no se observa colapso patológico de la vía aérea principal. Las estructuras vasculares mediastínicas no presentan alteraciones. Los pulmones se observan bien insuflados. Tenues densidades centrolobulillares en el lobulo superior derecho que pueden representar bronquiolitis respiratoria. Dos nódulos de 4 mm de diámetro en el lobulo superior derecho. No se observa foco de condensación. No se observa derrame pleural. Cámaras cardíacas de tamaño normal. No se observa linfonodos mediastínicos aumentados de tamaño.